Hallazgos: Tubo traqueal bien posicionado. Tráquea distal y bronquios principales permeables. Pulmones poco insuflados, atelectasia pasiva compresiva con bronquios permeables de los segmentos basales de ambos lóbulos inferiores, moderado derrame pleural bilateral, el que ha disminuido con respecto a estudio previo. El corazón y los vasos del mediastino son de calibre y trayecto normal, corazón aumentado de tamaño, crecimiento de aurícula izquierda. Arteria pulmonar de calibre conservado. Aorta torácica de calibre normal, moderada calcificación del arco y segmento descendente. Sonda enteral por esófago torácico con extremo distal dirigido al estómago. No observo neumotórax ni neumomediastino. Linfoadenopatías mediastínicas paratraqueales y prevasculares, de 3 mm no confluentes.
Impresión diagnóstica: Atelectasia pasiva bibasal, y derrame pleural, que ha disminuido con respecto estudio previo. Adenopatías mediastínicas multicompartimentales , posiblemente reactivas. Ateromatosis aórtica. Cardiomegalia, crecimiento de aurícula izquierda.